Tomografía computada de tórax

Hallazgos:
Adecuado contraste de la arteria pulmonar y sus ramas, persiste pequeño defecto de llenado central en la rama para el segmento anterior del lóbulo superior derecho, compatible con trombo conocido. Tronco de la arteria pulmonar de calibre normal, mide 27 mm. Cámaras cardíacas de tamaño conservado, con adecuada relación, no se observa derrame pericárdico. Aorta torácica permeable de calibre normal, con algunas calcificaciones parietales. Calcificaciones en el trayecto de las arterias coronarias. Derrame pleural laminar izquierdo, sin cambios. No se observaron adenopatías. Sonda enteral avanzada al fondo gástrico. Catéteres centrales yugular derecho y periférico izquierdo con extremos en vena cava superior y aurícula derecha, respectivamente. Vía aérea principal permeable, secreciones en el lumen de la tráquea. Tubo traqueal a 31 mm de la carina. Atelectasia parcial de los lóbulos inferiores, la derecha ha disminuido levemente de tamaño, la izquierda similar. No se observa focos de condensación ni nódulos de carácter sospechoso. Sin lesiones óseas de carácter agresivo.

Impresión:
Leve disminución de tamaño de la atelectasia del lóbulo inferior derecho, resto del examen sin variaciones significativas.